Hallazgos:
En el parénquima pulmonar no hay nódulos ni áreas de condensación, tampoco observo signos de compromiso intersticial. No observo derrame pleural ni pericardio. Corazón, grandes vasos del mediastino de calibre y trayecto conservado, no hay adenopatías mediastínicas.

Impresión:
Sin hallazgos de carácter patológico.